Tomografía computada de tórax
Hallazgos: Los nódulos pulmonares permanecen estables sin cambios de morfología ni tamaño. No han aparecido otros nódulos. No se observan focos de condensación pulmonar. Grandes vasos de configuración y calibre conservado. Corazón de tamaño normal. Linfonodos mediastínicos sin alteración.
Impresión: Nódulos pulmonares sin cambios al comparar con estudios previos.